TC de tórax
Descripción de hallazgos: Arteria pulmonar adecuadamente contrastada, de calibre normal. No se observan defectos de llene sugerentes de tromboembolismo pulmonar. Aorta de calibre conservado, con placas de ateroma calcificadas en su pared. Corazón aumentado de tamaño. Adenopatías paratraqueales y subcarinales de hasta 20 mm de diámetro mayor. No se observa derrame pericárdico ni pleural. En la periferia de ambos pulmones, con predominio bibasal se observa engrosamiento intralobulillar asociado a bronquiectasias por tracción, compatible con fibrosis. También se observa septos interlobulillares engrosados. Engrosamiento pleural con calcificaciones a izquierda. No se observan focos de condensación ni masas pulmonares. Disminución de volumen del hemitórax izquierdo. Calcificaciones de arterias coronarias. Incidentalmente en los cortes abdominales se observan signos de daño hepático crónico con una lesión en el segmento IV A que mide 21 mm.
Impresión diagnóstica: Examen negativo para TEP. Enfermedad pulmonar intersticial con elementos de fibrosis asociado a engrosamiento pleural con placas calcificadas a izquierda, lo que puede guardar relación con enfermedad relacionada con asbesto. Ateromatosis cálcica aórtica y coronaria. Cardiomegalia. Signos de daño hepático crónico y lesión focal hepática, que se debe caracterizar con tomografía computada de abdomen y pelvis trifásica. Adenopatías mediastínicas.